TC DE TÓRAX
HALLAZGOS: Árbol traqueo bronquial principal permeable. Enfisema centrolobulillar y paraseptal en lóbulos superiores sin cambios. Opacidades reticulares periféricas bilaterales de similares características que en estudio previo. No se identifican focos de condensación ni nódulos mayores de 4 mm. Granulomas calcificados sin cambios. Superficies pleurales y pericardio sin alteraciones. Corazón y grandes vasos mediastínicos de trayecto normal. Dilatación de la raíz aórtica, de sus porciones ascendente y descendente proximal, sin cambios. No se observa linfonodos mediastínicos aumentados de tamaño. Linfonodos hiliares de hasta 12 mm a derecha, sin variaciones. Esqueleto óseo torácico sin lesiones traumáticas ni infiltrativas evidentes. Lesión esclerótica en 4° arco costal derecho, inespecífica y sin cambios respecto a examen previo.
IMPRESIÓN: Examen sin cambios significativos.